Hallazgos:
Vía aérea principal permeable. No se observa focos de condensación ni nódulos pulmonares de morfología sospechosa. Dos nódulos cisurales derechos compatibles con linfonodos intrapulmonares, que no han variado. Grandes vasos mediastínicos permeables y de calibre normal. Corazón de tamaño normal, no se observa derrame pericárdico. Linfonodos mediastínicos de tamaño normal. No se observa derrame pleural ni nódulos pleurales. Sin lesiones óseas de carácter agresivo.

Impresión:
Sin evidencia de diseminación secundaria.